Informe de TC de tórax
Descripción de hallazgos: Alteración de la morfología torácica secundaria a escoliosis. Árbol traqueo-bronquial principal permeable. Leve engrosamiento de las paredes bronquiales. Parénquima pulmonar sin imágenes de condensación. No se identifican nódulos pulmonares mayores a 4 mm. Superficies pleurales y pericardio sin alteraciones. Corazón de tamaño normal. Grandes vasos mediastínicos de trayecto y calibre conservado. Calcificaciones parietales del arco aórtico. Linfonodos mediastínicos de tamaño conservado. Hernia hiatal, con ascenso del fondo gástrico. Nódulo tiroideo izquierdo con realce heterogéneo 18 mm.
Impresión: Estudio sin imágenes de bronquiectasias. Leve engrosamiento de las paredes bronquiales, inespecífico. Ateromatosis cálcica de la aorta.